INFORME DE TC DE TÓRAX
DESCRIPCIÓN DE HALLAZGOS: Árbol tráqueo-bronquial principal permeable. Grandes vasos mediastínicos de trayecto y calibre normal. Pulmones bien insuflados. Imagen aérea de 18 mm en relación a una opacidad mal definida en el segmento posterior del lóbulo superior derecho, asociada a tenue foco en vidrio esmerilado, que puede ser la evolución de una lesión cavitada. Leve enfisema centrolobulillar del lóbulo superior izquierdo. Nódulos pulmonares de hasta 4 mm en el segmento apical del LSD y en el segmento posterobasal del LII. Derrame pleural laminar derecho. Adenopatía hiliar derecha de 11 mm. No se observa linfonodos mediastínicos aumentados de tamaño. Corazón de tamaño normal. Esqueleto óseo sin lesiones de aspecto agresivo.
IMPRESIÓN: Imagen aérea en el segmento posterior del lóbulo superior derecho, posiblemente en relación a la evolución de un absceso pulmonar en vías de resolución. Derrame pleural laminar derecho. Leve enfisema pulmonar. Pequeños nódulos pulmonares de naturaleza indeterminada.